HALLAZGOS: Aorta torácica permeable y de calibre conservado. No se observa flap de disección, hematoma intramural ni cambios inflamatorios perivasculares. Placas de ateroma parcialmente calcificadas aórticas y en troncos supraaórticos, en la aorta descendente varias placas hipodensas presentan superficie irregular. Tronco arterial pulmonar de calibre normal. Corazón aumentado de tamaño a expensas del VI, que presenta adelgazamiento e hipodensidad del la región septoapical. Raíz aórtica de calibre normal. El origen de las arterias coronarias normal, presentan placas calcificadas. No se observa adenopatías. Hernia hiatal por deslizamiento. No se observa derrame pleural. Pequeños nódulos hipodensos tiroideos bilaterales. Vía aérea principal permeable. Bronquiectasias cilíndricas en lóbulo medio y lóbulos inferiores. No se observa focos de condensación ni nódulos pulmonares sospechosos. Bandas atelectásicas bibasales. Mínimo engrosamiento septal liso pulmonar derecho, inespecífico. Esqueleto torácico sin lesiones traumáticas ni destructivas.
IMPRESIÓN DIAGNÓSTICA: Ateromatosis aortocoronaria. Dilatación ventricular izquierda, con secuela isquémica septoapical. Hernia hiatal. Bronquiectasias bilaterales. Pequeños nódulos tiroideos.